TOMOGRAFÍA COMPUTADA DE TÓRAX
HALLAZGOS: Tráquea y bronquios principales permeables. No se observa imágenes de condensación. Marcado aumento del tamaño de la lesión solida pulmonar del segmento superior del lóbulo inferior derecho (imagen 123), adyacente al aspecto medial de la superficie pleural. Actualmente mide 40 mm de diámetro mayor ( vs 20 mm en el previo). Se ha hecho evidente otra lesión nodular solida también del lóbulo inferior, cerca a la cisura, mide 16 mm (imagen 163). Nódulos del pulmón derecho de menos de 5 mm (imágenes 83, 148, 162 y 184) sin cambios. Leve enfisema centrolobulillar. Grandes vasos mediastínicos de trayecto y calibre normales. Ateromatosis aortica . Corazón de tamaño normal. No se observa derrame pericárdico. Superficies pleurales sin alteraciones, sin derrame. No se observa linfonodos mediastínicos mayores de 10 mm. Esqueleto torácico sin lesiones infiltrativas evidentes. Secuelas de fracturas cuarto y quinto arcos costales a derecha. Costilla cervical izquierda. Pequeño focos escleróticos en algunos arcos costales, de carácter inespecífico. Reservorio de quimioterapia en región pectoral derecha, con extremo distal del catéter situado en vena cava superior.
IMPRESIÓN: Masa pulmonar del segmento superior del lóbulo inferior derecho de mayor tamaño que en estudio previo. Aparición de un nódulo nuevo del lóbulo inferior derecho. Restantes nódulos pulmonares estables.